Antecedentes clínicos: Sospecha de malformación arteriovenosa.
Hallazgos: El lóbulo inferior derecho disminuido de volumen que impresiona ser postquirúrgico. En la periferia del LID se identifican vasos arteriales y venosos dilatados, tortuosos con disposición compatible con malformaciones arteriovenosas. La vena pulmonar inferior derecha se observa dilatada y tortuosa desde la región central. La arteria para el LID de calibre conservado y permeable. No hay evidencias de TEP. Las arterias bronquiales y frénica inferior derecha también se observan dilatadas e impresionan participar de las malformaciones descritas. Via aérea permeable. No se observan focos de condensación o nódulos. Engrosamiento del tejido adiposo extrapleural basal derecho. Corazón y grandes vasos sin cambios. No se observan signos de sobrecarga derecha. Linfonodos hiliares y mediastínicos de tamaño normal. Estructura ósea sin lesiones.
Impresión diagnóstica: Malformaciones arteriovenosas periféricas en el LID. Dilatación de arterias bronquiales y frénica derecha.